INFORME DE TC DE TÓRAX

HALLAZGOS:
Árbol traqueo-bronquial principal permeable. Pulmones sin imágenes de condensación ni nódulos de aspecto sospechoso. Pequeño nódulo calcificado de 2 mm en LSD. Superficies pleurales y pericardio sin alteraciones. Corazón de tamaño normal. Grandes vasos mediastínicos de trayecto y calibre normales. No se observan linfonodos mediastínicos aumentados de tamaño. Esqueleto torácico sin lesiones de aspecto agresivo. Foco de enostosis en una vértebra dorsal baja sin cambios. Reservorio de quimioterapia en región pectoral derecha con extremo distal del catéter en unión cavoatrial.

IMPRESIÓN:
Examen sin evidencias de diseminación torácica.